Hallazgos:
Cambios postquirúrgicos de esofagectomía. Ascenso gástrico mediastínico derecho con anastomosis esófago gástrica latero-lateral. Se identifica colección hidroaérea de 5 cm de diámetro aproximadamente adyacente a la pared gástrica con paso de contraste oral en su interior desde el aspecto inferior derecho adyacente a la anastomosis proximal en la región de la tubulización gástrica, de 6 mm. Edema del tejido graso mediastínico adyacente. Leve neumomediastino. Tráquea y bronquios principales de bifurcación de calibre normal, permeables. Leve neumotórax derecho. Tubo pleural derecho en buena ubicación. Atelectasia pasiva en segmentos pulmonares derechos adyacentes a ascenso gástrico previamente descritos. Atelectasias subsegmentarias basales bilaterales. No se identifican áreas de condensación, lesiones nodulares pulmonares ni derrame pleural significativo. Corazón de tamaño y configuración normales. Arteria pulmonar de calibre conservado. Aorta de calibre y trayecto normales. Catéter yugular derecho con extremo distal en vena cava superior. No se identifican adenopatías periesofágicas en la actualidad. No se han agregado adenopatías. Enfisema moderado al tejido subcutáneo en tórax derecho y en plano intermuscular. Cambios quirúrgicos en cuello lateral izquierdo. Enfisema de las partes blandas cervical. No se observan colecciones líquidas a este nivel. Hernia de la pared abdominal anterior lateral al recto derecho de 31 mm, en sitio inserción del trocar quirúrgico. Resto sin cambios.

Impresión diagnóstica:
Cambios postquirúrgicos de esofagectomía con esófago gastro-anastomosis. Colección hidroaérea adyacente a la pared gástrica en el mediastino secundario a una filtración de la modificación tubular gástrica cercana a la anastomosis esofagogástrica. Leve neumomediastino. Leve neumotórax derecho residual. Tubo pleurostomía derecha y atelectasia pasiva de segmentos pulmonar adyacentes al ascenso gástrico. Moderado enfisema de las partes blandas de la pared torácica.